Tomografía computada de tórax
Hallazgos: Árbol traqueo bronquial principal permeable. No se observa focos de condensación ni nódulos pulmonares mayores a 4 mm. Atelectasias bibasales subsegmentarias. No se observa derrame pleural ni pericardico. Corazón aumentado de tamaño, a expensas de las aurículas, especialmente de la aurícula izquierda. Ateromatosis cálcica de arterias coronarias. Grandes vasos mediastínicos de calibre y trayecto conservado. El tronco de arteria pulmonar mide 24 mm. Ateromatosis aórtica y supraaórtica. Imagen esclerótica que compromete parte del cuerpo vertebral de la vértebra D4 y sus elementos posteriores, no asociado a componente de partes blandas. Otra imagen esclerótica en el décimo arco costal posterior derecho. No se observa linfonodos mediastínicos aumentados de tamaño. En el mediastino anterior, por delante del tronco arterial braquiocefálico, se identifica un nódulo de baja densidad de aproximadamente 18 x 9 mm, parcialmente definido, sin alteración del tejido circundante. Pequeña hernia hiatal por deslizamiento y pequeña hernia diafragmática posterior izquierda con contenido adiposo. Tiroides heterogénea, pequeña, con algunos nódulos hipodensos.
Impresión diagnóstica: Cardiomegalia. Lesiones escleróticas de D4 y décima costilla derecha, inespecíficas. Nódulo de baja densidad en mediastino anterior, pudiera ser de origen tímico. Ateromatosis coronaria y aórtica.